Hallazgos: Árbol tráqueobronquial principal permeable. Parénquima pulmonar sin imágenes de condensación. Ha aparecido un nódulo sólido de 13 mm en el segmento latero basal del LID, de densidad de partes blandas y contornos definido. Se ha resuelto el nódulo sólido en el LSD. Corazón de tamaño normal. No se observa derrame pericardico. Grandes vasos mediastínicos de trayecto y calibre conservado. No se observan linfonodos mediastinicos aumentados de tamaño. Adenopatías hiliares derechas. No se observa derrame pleural. Esqueleto torácico sin lesiones destructivas.
Impresión diagnóstica: Nódulo pulmonar del LSD de reciente aparición. Considerar una Aspergilosis invasiva en el diagnóstico etiológico.